INFORME DE TC DE TÓRAX
HALLAZGOS: Examen técnicamente adecuado, con buena opacificación de la arteria pulmonar y sus ramas. Se observan pequeños defectos de llene central en las porciones proximales de las ramas de la arteria pulmonar para los segmentos lateral y medio del lóbulo medio, con obstrucción parcial. Tronco de la arteria pulmonar de 26 mm de diámetro. Cámaras cardiacas de tamaño conservado, con relación VD/VI < 1. Grandes vasos mediastínicos de calibre y trayecto normales. Aumento del diámetro de la vena ácigos y hemiácigos, sin cambios significativos con respecto estudio previo y sin defectos de llene en su interior. Vena cava superior permeable, aurícula derecha de calibre normal, permeable. Extenso edema difuso de la parte baja de la pared torácica, de menor magnitud que en el estudio previo, asociado a una extensa red de colaterales venosas superficiales por la pared torácica, principalmente hacia venas subclavias. No se observan linfonodos mediastínicos mayores de 10 mm. Árbol traqueo-bronquial principal permeable. Pulmones sin imágenes de condensación ni nódulos mayores de 6 mm. Leve derrame pleural derecho asociado a atelectasias parciales de los porciones posteriores del lóbulo inferior. Mínimo derrame pleural izquierdo. Pericardio sin alteraciones. Esqueleto torácico sin lesiones traumáticas ni infiltrativas evidentes.
IMPRESIÓN: Trombosis parcial en las arterias para los segmentos medio y lateral del lóbulo medio, sin sobrecarga derecha. leve derrame pleural bilateral, asociada a atelectasias parciales del de la porciones posteriores del lóbulo inferior derecho. Dilatación de las venas ácigos y hemiácigos y colaterales venosas superficiales, sin cambios. Menor magnitud del edema generalizado. Resto del estudio sin cambios significativos con respecto a estudio previo.